Informe de TC de tórax
Descripción de hallazgos: Árbol traqueo bronquial principal permeable. Foco de condensación en lóbulo medio y ambos lóbulos inferiores. No se observa linfonodos mediastínicos aumentados de tamaño. En el foco de condensación del lóbulo inferior izquierdo se observa un componente atelectásico provocado por compresión de la aorta descendente elongada. Acentuados cambios ateromatosos en la aorta. En la aorta descendente distal se observa una dilatación sacular posiblemente secuela de ulcera penetrante, de aproximadamente 3 cm de longitud con una profundidad de aproximadamente 11 mm. En la aorta descendente proximal se observa imagen de pequeña úlcera penetrante. No se observa derrame pleural. No se observa derrame pericárdico. Calcificaciones en el plano de la válvula aórtica. Calcificaciones en arterias coronarias.
Impresión diagnóstica: Imagen compatible con neumonia multifocal. Acentuados cambios ateromatosos en la aorta torácica con imagen de ulcera penetrante en aorta descendente proximal y pequeño aneurisma sacular en aorta descendente distal.